TC de tórax
Hallazgos: Árbol traqueo-bronquial principal permeable. No se observan imágenes de condensación ni nódulos sospechosos. Extenso neumomediastino que compromete todos los compartimientos y se extiende a la región cervical y facial inferior, disecando los planos musculares y compartimentos cervicales. Leve neumotórax de predominio a derecha. Corazón de tamaño normal. Grandes vasos mediastínicos de trayecto y calibre normales. No se observan linfonodos mediastínicos aumentados de tamaño. Esqueleto torácico sin lesiones traumáticas ni infiltrativas evidentes.
Impresión: Extenso neumomediastino con extensión a la región cervical y facial baja observándose en enfisema subcutáneo y disección de los planos musculares. Leve neumotórax de predominio a derecha